Descripción de hallazgos: Examen técnicamente adecuado, con buena opacificación de la arteria pulmonar y sus ramas. No se observa defectos de llene en el árbol arterial pulmonar compatibles con trombos. Tronco de la arteria pulmonar de calibre normal, mide 22 mm de diámetro. Cámaras cardiacas de tamaño conservado, con relación VD/VI < 1. Restantes vasos mediastínicos sin alteraciones. No se observan linfonodos mediastínicos aumentados de tamaño. Leve disminución del derrame pleural bilateral, de moderada cuantía. Pericardio sin alteraciones. Glándula tiroides pequeña y heterogénea. Tubo endotraqueal a 39 mm de la carina. Árbol traqueo-bronquial principal permeable. Secreciones en el lumen del bronquio lobar inferior izquierdo, con extensión ramas segmentarias. Atelectasia parcial de los lóbulos inferiores, sin cambios. No se identifica imágenes de condensación. Prácticamente han desaparecido las densidades nodulares y en vidrio esmerilado. Sonda enteral infradiafragmática. Fracturas de las plataformas superiores de cuerpos vertebrales dorsales bajos, sin cambios. Catéter yugular derecho con extremo distal en vena cava superior.
Impresión: Examen sin evidencias de tromboembolismo pulmonar. Derrame pleural bilateral, de leve menor cuantía que en examen previo. Resolución de las opacidades nodulares y en vidrio esmerilado bilaterales. Resto sin cambios.